TC DE TÓRAX

HALLAZGOS:
Importante derrame pleural derecho con atelectasia completa de aspecto pasivo del lóbulo inferior y parcial del lóbulo medio. No se observan signos de loculación. La densidad del derrame descrito es homogénea. En el pulmón izquierdo se observan opacidades en vidrio esmerilado de distribución parchada, la mayoría de ellas periféricas asociado a retículo intra lobulillar, inespecíficas, que pudieran corresponder a manifestación de un compromiso infeccioso. Grandes vasos de configuración normal. Corazón de tamaño normal. No se observa derrame pericárdico. No se observa linfonodos hiliares o mediastínicos aumentados de tamaño. Ascitis y signos de daño hepático crónico.

IMPRESIÓN DIAGNÓSTICA:
Moderado derrame pleural derecho asociado a condensación atelectásica en el lóbulo inferior y parte del lóbulo medio. Las opacidades pulmonares visibles del lóbulo superior izquierdo son inespecíficas. Pudieran corresponder a manifestación de una enfermedad infecciosa.